Tomografía computada de tórax
Hallazgos: Vía aérea principal permeable. Múltiples focos de condensación de predominio en segmentos posteriores de lóbulos inferiores y de vidrio esmerilado parcheados en todo los lóbulos pulmonares de predominio periférico. Patrón reticular acompañando a las zonas en vidrio esmerilado. Sin derrame pleural ni neumotórax. Corazón de tamaño normal, no se identifica derrame pericárdico. Calcificación de la valvula mitral. Grandes vasos mediastínicos de calibre normal. Ateromatosis aórtica. No se identifican adenopatías mediastínicas.
Impresión diagnóstica: Neumonía multifocal con patrón altamente sugerente de COVID-19 - patrón típico.